Descripción de hallazgos: Árbol traqueo bronquial permeable. No se observan imágenes de condensación. No se observan nódulos pulmonares. No se observa derrame pleural. Linfonodos mediastínicos de tamaño normal. Grandes vasos y corazón de tamaño normal. Algunas calcificaciones parietales en el arco aórtico y aorta descendente. Pericardio sin alteraciones. No se observan lesiones óseas, traumáticas ni destructivas. Signos de mastectomía izquierda. Reservorio de quimioterapia subcutáneo pectoral izquierdo, con extremo distal insinuado en vena cava superior. Hernia Bochladek izquierda con contenido adiposo. Pequeña hernia hiatal por deslizamiento.
Impresión: Sin evidencias de diseminación torácica de enfermedad de base.